Hallazgos: Árbol traqueo-bronquial principal permeable. No se observan imágenes de condensación. Estabilidad en tamaño del nódulo sólido en LSI (imagen 38). No han aparecido nuevos nódulos. Superficies pleurales y pericardio sin alteraciones. Corazón y grandes vasos sin variaciones. Linfonodo paraaórtico de 10 mm, sin cambios. Resto sin variaciones.
Impresión diagnóstica: Examen sin cambios significativos respecto a examen previo.